TC de tórax
Hallazgos: Árbol tráqueo bronquial principal permeable. Pequeño quiste aéreo paratraqueal posterior derecho. No se observa focos de condensación. Nódulo de 4 mm en el segmento anterior del lóbulo superior derecho, en situación peri cisural (imagen 117), que puede corresponder a un linfonodo intrapulmonar. No se observan otros nódulos mayores de 4 mm. Superficies pleurales y pericardio sin alteraciones. Corazón de tamaño normal. Grandes vasos mediastínicos de calibre y trayecto normales. Tronco de la arteria pulmonar de 25 mm de diámetro. Linfonodo retrotraqueal superior derecho de 11 mm. Esqueleto torácico sin lesiones destructivas ni infiltrativas evidentes.
Impresión: Adenopatía retrotraqueal superior derecha, indeterminada.